HALLAZGOS: Tráquea permeable. Tapón mucoso en el bronquio para el lóbulo inferior, determinando atelectasia de dicho lóbulo, con fenómeno de hiperinsuflación compensatoria de la língula. Los nódulos pulmonares previamente descritos no demuestran variación significativa respecto de su tamaño. Tampoco se identifica aparición de nuevos nódulos en el presente estudio. Pequeñas opacidades reticulares en el segmento medial del lóbulo medio, no presentes en estudio previo. Pericardio sin alteraciones. Leve derrame pleural a izquierda, no presente en estudio previo. Corazón de tamaño normal. Grandes vasos mediastínicos sin alteraciones. No se identifica linfonodos mediastínicos mayores a 10 mm en su eje menor. No se observa lesiones destructivas en la columna dorsal.
IMPRESIÓN: Atelectasia del lóbulo inferior izquierdo secundaria a tapón mucoso. Leve derrame pleural a izquierda, no presente en estudio previo. Resto sin cambios.